Tomografía computada de tórax

Descripción de hallazgos:
Vía aérea principal permeable. Bronquiectasias cilíndricas en todos los segmentos pulmonares, de predominio en los lóbulos inferiores, sin cambios. No se observa focos de condensación. Bandas parenquimatosas en el segmento superior del lóbulo inferior derecho y lateral del lóbulo medio, con disminución de volumen de dichos segmentos, de aspecto secuelar, sin variaciones. No se identifican nódulos sospechosos. No se observa derrame pleural. Corazón de tamaño normal, sin derrame pericárdico. Grandes vasos mediastínicos permeables, de trayecto y calibre normal. Linfonodos de tamaño normal, algunos linfonodos hiliares calcificados. Pequeña hernia hiatal por deslizamiento, sin cambios. No se observa lesiones óseas de aspecto agresivo. Pequeño nódulo tiroideo izquierdo hipodenso de 4 mm. Lesiones quísticas renales derechas, parcialmente visualizadas. Leve dilatación de la vía biliar intrahepática.

Impresión:
Bronquiectasias bilaterales, sin cambios. Pequeña hernia hiatal. Pequeño nódulo tiroideo izquierdo.